Informe de TC de tórax

Descripción de hallazgos:
Se logra adecuado contraste a nivel de arteria pulmonar y ramas segmentarias. No se observan defectos de llene sugerentes de trombos. Arteria pulmonar a nivel de la bifurcación de calibre normal. Cámaras cardiacas de tamaño normal, sin desviación de septo y con relación VD/VI menor a 1. Árbol tráqueo-bronquial principal permeable. Grandes vasos mediastínicos de trayecto y calibre normal. Pulmones sin imágenes de condensación. Nódulo subsólido de 4 mm en el segmento lateral del LM. Opacidad calcificada de aspecto benigno en el segmento anterior del LSD. Opacidades en banda de aspecto atelectásico bibasales. Leve enfisema centrolobulillar. Superficies pleural y pericárdica sin alteraciones. No se observa linfonodos mediastínicos aumentados de tamaño. Algunos linfonodos calcificados. Esqueleto óseo sin lesiones destructivas. Cambios degenerativos de la columna dorsal.

Impresión:
Examen sin evidencias de tromboembolismo pulmonar. Pequeño nódulo subsólido en el LM, se sugiere controlar en 3 meses. Escaso enfisema centrolobulillar.